Tomografía computada de tórax
Descripción de hallazgos: Tubo endotraqueal bien posicionado. Bronquios principales permeables. No se observan nódulos. Extenso derrame pleural bilateral con condensaciones atelectásicas asociadas. Vasos mediastínicos sin alteraciones. No se observan adenopatías mediastínicas. Corazón de tamaño normal.
Impresión: Extenso derrame pleural bilateral con atelectasias pasivas secundarias.